Descripción de hallazgos:
Examen técnicamente adecuado, con buena opacificación de la arteria pulmonar y sus ramas. No se observan defectos de llene en el árbol arterial pulmonar compatibles con trombos. Tronco de la arteria pulmonar de 22 mm de diámetro. Cámaras cardiacas de tamaño levemente aumentado de forma global, con relación VD/VI < 1. Leve reflujo del medio de contraste hacia venas hepáticas. Grandes vasos mediastínicos de diámetro normal. Placas ateromatosas calcificadas de aorta torácica, vasos supraaórticos y arterias coronarias. No se observan linfonodos mediastínicos aumentados de tamaño. Adenopatía paracardíaca derecha. Derrame pleural bilateral de mayor cuantía a derecha, asociado a atelectasias pasivas. Pericardio sin alteraciones. Árbol traqueo-bronquial principal permeable. No observo imágenes de condensación. . Patrón de atenuación en vidrio esmerilado bilateral, con algunas áreas de patrón en mosaico principalmente en las bases, asociado a engrosamiento septal interlobulillar de predominio periférico, y algunos nódulos subsólidos bilaterales en el mismo contexto, el más prominente en la región apical derecha de 11 mm. Esqueleto torácico sin lesiones traumáticas ni infiltrativas evidentes. Hígado con leve prominencia del lóbulo caudado hepático, aumento de los espacios intercisurales y bordes romos. Mínima cantidad de líquido perihepático.

Impresión:
Examen sin evidencias de tromboembolismo pulmonar. Signos de edema pulmonar intersticial leve. Derrame pleural bilateral de mayor cuantía a derecha, asociado a atelectasias pasivas. Cardiomegalia leve. Adenopatía paracardíaca derecha, inespecífica. Ateromatosis aórtica, de vasos supraaórticos y de arterias coronarias. Algunos signos de daño hepático crónico asociado a mínima ascitis. Evaluar dirigidamente.